TC de tórax

Hallazgos:
Árbol traqueo-bronquial principal permeable. Pulmones sin imágenes de condensación. Discreto retículo periférico en las bases pulmonares y regiones anteriores del lóbulo superior izquierdo. Nódulos de hasta 6 mm subpleurales bilaterales, con aspecto de linfonodos intrapulmonares. No se observa nódulos sospechosos. Superficies pleurales y pericardio sin alteraciones. Corazón de tamaño normal. Ateromatosis coronaria. Grandes vasos mediastínicos de trayecto y calibre normales. Ateromatosis aórtica, con presencia placas calcificadas en la raíz aórtica, en el arco y en la aorta descendente, sin comprometer la aorta ascendente tubular. No se observa linfonodos mediastínicos aumentados de tamaño. Esqueleto torácico sin lesiones traumáticas ni infiltrativas evidentes. Pequeña hernia hiatal por deslizamiento. Pequeñas lesiones focales hepáticas izquierdas hipodensas, de aspecto quístico.

Impresión diagnóstica:
Elementos compatibles con enfermedad pulmonar intersticial inicial. Ateromatosis aórtica y coronaria. Hernia hiatal.